Tomografía computada de tórax
Hallazgos: Árbol traqueo-bronquial principal permeable. Atelectasia parcial del lóbulo superior izquierdo. Bronquiectasias cilíndricas y quísticas en el lóbulo superior izquierdo, asociadas a bandas parenquimatosas de aspecto cicatricial. En el espesor de una cavidad del LS se identifica un nódulo hipodenso con “signo del aire creciente”, que mide 17 X 29 mm, asociada de foco de relleno alveolar adyacente. Bronquiectasias cilíndricas en el lóbulo inferior izquierdo de menor magnitud. Pulmones adecuadamente insuflados, sin imágenes de condensación ni nódulos sospechosos. Superficies pleurales y pericardio sin alteraciones. Corazón de tamaño normal. Grandes vasos mediastínicos de trayecto y calibre normales. No se observan linfonodos mediastínicos aumentados de tamaño. Esqueleto torácico sin lesiones traumáticas ni infiltrativas evidentes.
Impresión diagnóstica: Bronquiectasias cilíndricas y quísticas en el lóbulo superior izquierdo y atelectasia parcial. Lesión nodular intracavitaria en el lóbulo superior izquierdo con aspecto de un micetoma. Bronquiectasias en el lóbulo inferior izquierdo.